Tomografía computada de tórax
Hallazgos: Tráquea y bronquios principales permeables y de calibre normal. Moderado enfisema pulmonar de predominio centro lobulillar. En el parénquima pulmonar se observan múltiples nódulos con aspecto de metástasis. Los de mayor tamaño se ubican: uno en el segmento anterior del lóbulo superior derecho, mide 8 mm, y otro se ubica en el segmento lingular, mide 12 mm. En el lóbulo inferior izquierdo se observa una masa que ocupa el segmento lateral y posterior que mide 7.5 x 5 cm, asociado a derrame pleural, este último con evidencias de engrosamiento pleural no evidentemente nodular. Grandes vasos de configuración y calibre conservado. Ateromatosis aórtica y de arterias coronarias. Corazón de tamaño normal. Marcapasos con electrodo tricameral ubicado en ventrículo derecho, aurícula y a través del seno coronario en la vena interventricular anterior. Protésis valvular mitral. No se observa derrame pericárdico. By pass coronarios. Imagen de colección en el mediastino anterior, de aspecto residual. Glándulas suprarrenales normales.
Impresión diagnóstica: Moderado enfisema pulmonar. Múltiples nódulos pulmonares bilaterales compatibles con metástasis. Masa en el lóbulo inferior izquierdo que puede corresponder a una gran metástasis o un primario pulmonar. Leve a moderado derrame pleural izquierdo. Ateromatosis aórtica y de arterias coronarias.